Hallazgos: Árbol traqueo-bronquial principal permeable. Opacidades en vidrio esmerilado de distribución periférica y peribroncovascular, que comprometen todos los lóbulos pulmonares, algunas de estas condensantes de predominio en las bases. No se identifican nódulos sospechosos. Superficies pleurales y pericardio sin alteraciones. Corazón aumentado de tamaño Tronco de la arteria pulmonar mide 37 mm de diámetro. Grandes vasos mediastínicos de trayecto y calibre normales. No se observan linfonodos mediastínicos aumentados de tamaño. Esqueleto torácico sin lesiones.
Impresión: Hallazgos altamente sugerentes de neumonía Covid 19. Cardiomegalia difusa Dilatación del tronco de la arteria pulmonar que puede corresponder a hipertensión pulmonar.